INFORME DE TC DE TÓRAX
DESCRIPCIÓN DE HALLAZGOS: Árbol traqueo-bronquial principal permeable. No se identifica focos de condensación ni nódulos de carácter sospechoso. Micronódulos bilaterales de predominio superior, ubicados en relación a los septos interlobulillares, ejes broncovasculares, superficie pleural y cisuras, reflejando un patrón de distribución perilinfático; en los lóbulos superiores agrupados formando pseudoplacas pleurales. No se observa derrame pleural. Corazón de tamaño normal. Pericardio sin alteraciones. Adenopatías hiliares y mediastínicas, las de mayor tamaño hiliares derechas de hasta 15 mm, sin calcificaciones ni áreas hipodensas. Esqueleto torácico sin lesiones traumáticas ni destructivas.
IMPRESIÓN: Patrón nodular perilinfático, asociado a adenopatias mediastínicas e hiliares, que plantean como diagnóstico diferencial sarcoidosis.